Tomografía computada de tórax

Hallazgos:
Árbol tráqueo-bronquial principal permeable. Secreciones en la traquea. Grandes vasos mediastínicos de trayecto y calibre normal. Aorta ascendente de 30 mm de diámetro. Aorta descendente de 25 mm de diámetro. Tronco arteria pulmonar de 22 de diámetro. Nódulo de 4 mm en el segmento anterior del LSD (imagen 65). Nódulo de 3 mm en el segmento anterior del LSI (imagen 66). Nódulo de 3 mm en el segmento lingular del LSI (imagen 119). Secreciones en tráquea. Sonda enteral con extremo distal infradiafragmático. Derrame pleural bilateral. Atelectasias pasivas basales en ambos lóbulos inferiores, mayor a derecha. Opacidades de relleno alveolar y áreas de vidrio esmerilado difusas bilaterales con predominio en el pulmón derecho. No se observan linfonodos mediastínicos aumentados de tamaño. Corazón de tamaño normal.

Impresión:
Derrame pleural bilateral. Atelectasias pasivas bilaterales. Opacidades en vidrio esmerilado y condensación que pueden estar en un contexto inflamatorio-infeccioso. Nódulos pulmonares de carácter indeterminado.